INFORME DE TC DE TÓRAX
DESCRIPCIÓN DE HALLAZGOS: Vía aérea principal permeable. No se observa focos de condensación ni nódulos pulmonares mayores de 4 mm. No se observa derrame pleural. No se visualiza la vena yugular interna derecha, hallazgo sugerente de trombosis crónica, descrito en examen previo. Restantes vasos mediastínicos de calibre normal, permeables. Corazón de tamaño normal, sin derrame pericárdico. No se observa adenopatías mediastínicas. Algunos linfonodos hiliares derechos calcificados. Esqueleto torácico sin lesiones destructivas.
IMPRESIÓN DIAGNÓSTICA: Sin evidencia de diseminación secundaria.